HALLAZGOS:
Condensación segmento lingular con un área extensamente cavitada que mide 6.6 x 4.9 cm. de diámetro y que presenta escasa cantidad de gas en su espesor. Esta lesión expande el parénquima y abomba la cisura hacia posterior. Con el uso de contraste endovenoso se insinúa una pared que lo rodea. En la región posterior e inferior del hemitórax izquierdo se observa leve derrame pleural con engrosamiento pleural asociado y algunos signos de loculación del derrame. En el lóbulo superior izquierdo se observa un pequeño foco de relleno alveolar cavitado. En el pulmón derecho no se observan hallazgos. Grandes vasos de configuración y calibre normal. No se observan linfonodos mediastínicos o hiliares aumentados de tamaño. Corazón normal.

IMPRESIÓN:
Neumonía abscedada de la língula. Derrame pleural izquierdo con algunos signos de loculación en la región posterior.